DESCRIPCIÓN DE HALLAZGOS:
Vía aérea principal permeable. No se observa imágenes de condensación. Opacidad focal pulmonar alargada parcialmente calcificada en lóbulo superior derecho, sin cambios. No se observa derrame pleural. Grandes vasos mediastínicos de trayecto y calibre conservados. Corazón de tamaño normal. Linfonodos mediastínicos de tamaño normal.

IMPRESIÓN DIAGNÓSTICA:
Examen sin evidencias de diseminación intratorácica de enfermedad de base.